Hallazgos:
Tráquea de calibre conservado y permeable, con tubo de traqueostomía con su extremo distal a 61 mm de la carina. Acumulo de secreciones en el bronquio fuente derecho. Aorta y vasos supraaórticos de calibre y trayecto conservado, permeables. Imagen sospechosa de trombo en rama del segmento anteromedial del lobulo inferior izquierdo. Cavidades cardiacas sin alteraciones. No se observa derrame pericárdico. No se observa adenopatías mediastínicas. Parénquima pulmonar de adecuada transparencia, con algunas imágenes cicatriciales apicales bilaterales. No se observa masas ni focos de condensación. No se observa derrame pleural ni neumotórax.

Impresión:
Imagen sospechosa de trombo en rama segmentaria anteromedial del LII (examen realizado sin técnica de angiopulmonar). /addendum 12/12/2011 Addendum escrito por: Addendum: Dilatacion aneurismática de la arteria subclavia derecha en su origen, alcanzando 2 cm de diámentro.